Informe de TC de tórax
Hallazgos: Adecuado contraste de la arteria pulmonar, que presenta un diámetro de 27 mm. y de sus ramas. Se observa defectos de llene compatibles con tromboembolismo pulmonar en ramas para el segmento superior y segmentos basales anterior y medial del lóbulo inferior, lóbulo medio y segmento anterior del lóbulo superior a derecha, y ramas para los segmentos ápicoposterior y anterior del lóbulo superior, língula y segmento basal anterior del lóbulo inferior a izquierda. Corazón levemente aumentado de tamaño en forma global. En especial la relación ventrículo derecho/izquierdo es menor a 1. Leve derrame pericardico. Aorta de trayecto y calibre habitual. Adenopatías mediastínicas aumentadas en numero y tamaño, que a nivel pretraqueal miden hasta 11 mm. en su eje axial. Traquea y bronquios principales permeables. Focos de condensación en los segmentos posterior del lóbulo superior e inferior a derecha y segmento superior del lóbulo inferior a izquierda. Moderado derrame pleural bilateral mayor a derecha. Hígado de forma, tamaño y densidad tomográfica conservada. No se identifican lesiones focales. Vesícula distendida de pared fina. Vía biliar fina. Páncreas, bazo, glándulas suprarrenales y riñones sin alteraciones. Estomago escasamente distendido de pared no evaluable. Leve cantidad de líquido libre intraabdominal, perihepático y periesplénico.
Impresión: Tromboembolismo pulmonar bilateral sin signos de sobrecarga del ventrículo derecho. Múltiples focos de condensación bilaterales que pudiesen corresponder a infartos, controlar su evolución. Adenopatías mediastínicas. Corazón levemente aumentado de tamaño. Leve derrame pericardico y moderado derrame pleural bilateral. Leve cantidad de líquido libre intraabdominal.